TC de tórax

Hallazgos:
Artefactos de movimiento. Examen técnicamente adecuado, con buena opacificación de la arteria pulmonar y sus ramas. No se observan defectos de llene en el árbol arterial pulmonar compatibles con trombos. Tronco de la arteria pulmonar de 22 mm de diámetro. Cámaras cardiacas de tamaño conservado, con relación VD/VI < 1. Grandes vasos mediastínicos sin alteraciones. No se observan linfonodos mediastínicos mayores de 10 mm. Superficies pleurales y pericardio sin alteraciones. Opacidades basales bilaterales asociadas a disminucion de volumen. Engrosamiento septal liso de predominio apical. Árbol traqueo-bronquial principal permeable. Engrosamiento bronquial. No se observa nódulos mayores de 3 mm. Esqueleto torácico sin lesiones traumáticas ni infiltrativas evidentes.

Impresión:
Examen sin evidencias de tromboembolismo pulmonar. Engrosamiento del intersticio axial y periferico sugerente de edema pulmonar. Atelectasias basales bilaterales.